Informe de TC de tórax

Hallazgos:
Tráquea y bronquios principales permeables. Estructuras vasculares mediastínicas de trayecto y calibre normales. Corazón de tamaño normal. Pericardio fino. No se observa linfonodos mediastínicos ni hiliares aumentados de tamaño. No se observan nódulos pulmonares sospechosos. Adenopatías cervicales conocidas. Provocan diminución de calibre de la vena yugular ipsilateral.

Impresión diagnóstica:
Sin evidencia de adenopatías intratorácica.